Informe de TC de tórax

Hallazgos:
La lesión mixta del segmento apicoposterior de lóbulo superior izquierdo ha crecido observándose actualmente como un nódulo completamente sólido de 30 mm de diámetro, de contornos espiculados. Contacta la superficie pleural en una extensión de 18 mm, sin evidencia categórica de invasión de la pared. En el hilio izquierdo ha aparecido una adenopatía de 9 x 13 mm de diámetro. Linfonodos mediastínicos de tamaño dentro de rangos normales. Escasas imágenes de enfisema paraseptal y centrolobulillar. En el lóbulo inferior derecho se observa opacidad focal con atenuación en vidrio esmerilado de 23 mm de diámetro, la que ha aumentado en tamaño y densidad con respecto a tomografía previa. Densidades reticulares periféricas con bronquiectasias por tracción y sin evidencia de panal en ambos campos pulmonares de predominio basal. Corazón aumentado de tamaño. Puente coronario aparentemente permeable. Tronco de la arteria pulmonar de calibre normal. Numerosas placas calcificadas en la paredes aórticas. Derrame pleural laminar bilateral.

Impresión:
Nódulo sólido de aspecto neoplásico en el lóbulo superior izquierdo. Adenopatía hiliar izquierda. Nódulo subsólido sospechoso de malignidad en el lóbulo inferior derecho. Enfermedad pulmonar difusa fibrosante, posiblemente UIP o NSIP fibrosa. Enfisema pulmonar leve.